Informe de TC de tórax

Descripción de hallazgos:
Se ha retirado el tubo traqueal Vía aérea principal permeable, con contenido hipodenso en tráquea distal y bronquio fuente derecho. Leve mejor insuflación pulmonar, persistiendo atelectasia parcial de los lóbulos inferiores, mayor a derecha. Leve derrame pleural bilateral, sin signos de loculación, que ha disminuido discretamente a derecha. Persiste un foco en vidrio esmerilado en segmento posterior del lóbulo superior derecho. condensación ni nódulos de carácter sospechoso. Leve enfisema pulmonar paraseptal. Grandes vasos mediastínicos permeables. Dilatación de las ramas principales de la arteria pulmonar. Calcificaciones parietales aórticas y en vasos coronarios. Corazón de tamaño normal. Sonda enteral avanzada a abdomen. Similares cambios inflamatorios del tejido adiposo en mediastino visceral, que no han variado significativamente en extensión ni tampoco se han delimitado colecciones. Prácticamente se han resuelto las burbujas de gas mediastínicas paraesofágicas. Drenaje cervical inferior izquierdo con extremo distal retroesofágico superior sin cambios. Resto del estudio sin cambios significativos.

Impresión diagnóstica:
Control de mediastinitis descendente, con cambios inflamatorios esperables en contexto post quirúrgico reciente. Derrame pleural bilateral leve, que ha disminuido respecto a estudio previo. Persistencia de un pequeño foco en vidrio esmerilado en lóbulo superior derecho, de posible origen inflamatorio infeccioso. Contenido hipodenso en bronquio fuente derecho y tráquea distal.